TOMOGRAFÍA COMPUTADA DE TÓRAX

DESCRIPCIÓN DE HALLAZGOS:
Árbol tráqueo-bronquial principal permeable. Pulmones adecuadamente insuflados. No se observa focos de condensación ni nódulos pulmonares. Superficies pleurales y pericardio sin alteraciones. Corazón de tamaño normal. Grandes vasos mediastínicos de trayecto y calibre normales. No se observa linfonodos mediastínicos o hiliares de tamaño aumentado. Esqueleto torácico sin lesiones destructivas. Disminución difusa de la densidad hepática.

IMPRESIÓN:
Esteatosis hepática difusa.